Informe de TC de tórax
Antecedentes: Estenosis de vena cava superior, enfermedad renal crónica.
Hallazgos: Vía aérea principal permeable. No se observa focos de condensación ni nódulos pulmonares sospechosos. Bandas atelectásicas basales izquierdas. No se identifica derrame pleural. Superficie pleural lisa. En fase venosa se observa contenido hipodenso en el lumen de la vena yugular interna a derecha y de la vena cava superior, con leve extensión a la vena innominada y el cayado de la vena ácigos. Las venas subclavias se encuentran permeables, así como la vena yugular interna izquierda. Colaterales venosas en la pared torácica anterior y lateral a derecha y en el mediastino a derecha, que llevan el drenaje venoso a través del sistema hemiácigos - ácigos a la vena cava inferior. Catéter tunelizado central derecho con extremo distal insinuado en aurícula derecha. Corazón de tamaño normal. No se observa trombos intracavitarios. No se observa derrame pericárdico. Linfonodos mediastínicos de tamaño normal. Aorta torácica de calibre conservado, permeable. Pequeña hernia hiatal por deslizamiento. Esqueleto torácico sin lesiones destructivas. Alteración difusa de la densidad ósea, compatible con hiperparatiroidismo. Signos de edema del tejido adiposo subcutáneo de la pared torácica anterior y superior derecha.
Impresión: Signos de trombosis crónica de venas cava superior y yugular interna derecha, según lo descrito.